TC de tórax
Descripción de hallazgos: Leve artefacto de movimiento respiratorio. Secreciones mucosas ocupando parcialmente el lumen de la tráquea y bronquio izquierdo. Tubo endotraqueal insinuado en bronquio fuente derecho. Condensación atelectásica en el segmento posterior del LSD, LID y segmentos basales del LII, de mayor magnitud que en estudio previo. Ha aparecido leve engrosamiento septal liso, junto a engrosamiento cisural y del intersticio axial. Ha disminuido el derrame pleural bilateral, siendo actualmente leve. No se observa nódulos pulmonares sospechosos. Corazón aumentado de tamaño. Leve derrame pericárdico. Arteria pulmonar aumentada de calibre, mide 33mm. La aorta mide 33 mm en el mismo nivel. Resto de los grandes vasos mediastínicos de trayecto y calibre normal. Ateromatosis cálcica de aorta descendente, arco, coronarias y vasos supraaórticos. Adenopatía paracardíaca derecha de 6 mm y otras pequeñas en la cadena mamaria interna derecha. Bocio difuso con pequeñas lesiones hipodensas. Esqueleto sin lesiones infiltrativas. Fractura por acuñamiento de noveno cuerpo vertebral torácico.
Impresión: Condensación atelectásica bilateral, especialmente en lóbulos inferiores, más extensa respecto a estudio previo. Algunos signos de edema pulmonar. Ha disminuido el derrame pleural bilateral. Resto sin cambios significativos.